Tomografía computada de tórax

Hallazgos:
Tráquea y bronquios principales permeables, secreciones adosadas a la pared posterior de la tráquea que se movilizaron tras la maniobra de toser. Pulmones regularmente expandidos, atelectasias parciales de ambos lóbulos inferiores. Nódulo pulmonar, de 5 mm en la língula, sin evidencias de cavitación (imagen 139). Nódulo paracisural a derecha, de forma ovalada, de 6 mm (imagen 106). Sutura de alambre esternal. Aorta torácica con prótesis valvular, se observa elongada y tortuosa. Corazón aumentado de tamaño con crecimiento de la aurícula izquierda. No observo derrame pericárdico ni derrame pleural.

Impresión:
Pequeños nódulos pulmonares de aspecto indeterminado. Cardiomegalia.